Informe de TC de tórax
Hallazgos: Se observa endoprótesis aórtica sin cambios, cubriendo cayado aórtico y aorta descendente toráxica. Trombosis proximal de la arteria subclavia izquierda sin cambios. By pass carótido-subclavio izquierdo permeable. El aneurisma trombosado presenta similares diámetros que en estudio previo, identificándose flujo filiforme a través de la pared medial e inferior de la endoprótesis, sin cambios con respecto a estudio previo. Dilatación de la raíz aórtica, mide 44 mm a nivel de los senos de valsalva. Aorta descendente de aspecto normal. No se observa flap de disección. La arteria pulmonar izquierda se encuentra permeable y permanece comprimida parcialmente por el aneurisma. No se observan linfonodos mediastínicos aumentados de tamaño. Ha aparecido un pequeño engrosamiento peribronquial en el segmento anterior del lóbulo superior derecho y una pequeña área de vidrio esmerilado en el segmento basal lateral del lóbulo inferior derecho. No se observan colecciones. Tiroides aumentada de tamaño sin variaciones. Superficies pleurales normales. No se observa derrame pleural ni neumotórax. Quiste hepático de 10 mm en el segmento IVa. Calcificaciones en relación a la cabeza del páncreas.
Impresión: Control de endoprótesis de aneurisma aórtico trombosado, con endoleak tipo III, sin variaciones con respecto a examen previo. Trombosis proximal de arteria la subclavia izquierda sin cambios. Pequeños focos de engrosamiento peribronquial y vidrio esmerilado pulmonares derechos, de probable origen inflamatorio.